Informe de TC de tórax
Descripción de hallazgos: Se logra adecuado contraste a nivel de arteria pulmonar y ramas segmentarias. No se observan defectos de llene sugerentes de trombos. Arteria pulmonar a nivel de la bifurcación mide 30 mm. Cámaras cardiacas de tamaño normal, sin desviación de septo y con relación VD/VI menor a 1. Árbol tráqueo-bronquial principal permeable. Pulmones bien insuflados, con imágenes de condensación bibasal y engrosamiento de pared de bronquios de ambos lóbulos inferiores. En el lóbulo medio y lingula se observan áreas de vidrio esmerilado y consolidación peribronquiales. Leve derrame pleural bilateral. Grandes vasos mediastínicos de trayecto y calibre normal. Placas ateromatosas aórticas. Se observa adenopatias aumentadas de tamaño, en región subaórtica de 16 mm, subcarinal de 14 mm, hiliar derecho 14 mm e hiliar izquierdo de 15 mm.
Impresión: Examen negativo para tromboembolismo pulmonar. Condensaciones basales bilaterales, que podrían ser de naturaleza infecciosa. Adenopatias mediastinicas e hiliares, posiblemente reactivas. Discreto derrame bilateral.